TC DE TÓRAX

HALLAZGOS:
Vía aérea principal permeable. No se observa focos de condensación. Tenue vidrio esmerilado parcheado de predominio periférico en el pulmón derecho y en el lóbulo inferior izquierdo. No se identifica nódulos pulmonares de carácter sospechoso ni derrame pleural. Grandes vasos mediastínicos de calibre normal. Corazón de tamaño normal, no se observa derrame pericárdico. Muy pequeña hernia hiatal por deslizamiento. No se observa adenopatías. No se observan lesiones óseas de carácter agresivo, cambio degenerativos en columna vertebral. Cages intersomáticos en columna cervical baja. Disminución difusa de la densidad hepática.

IMPRESIÓN:
Vidrio esmerilado bilateral, de aspecto inflamatorio, con patrón altamente sugerente de Covid 19. Esteatosis hepática difusa.